INFORME DE TC DE TÓRAX

HALLAZGOS:
Traquea y bronquios principales permeables, de calibre normales. Respecto al examen previo, el 30 de septiembre, persiste el foco de consolidación en el segmento anterior del lóbulo superior izquierdo, de leve menor tamaño, con una pequeña cavitación central que no era evidente en estudio previo, han disminuido los signos de edema del parénquima pulmonar adyacente. También se han resuelto algunas imágenes nodulares en la base pulmonar derecha. Los nódulos en el segmento posterior del lóbulo superior derecho actualmente tiene densidad en vidrio esmerilado. No observo adenopatías torácicas. Resto sin variación significativa.